Hallazgos:
Tráquea y bronquios principales permeables y de calibre normal. No se observan focos de condensación ni signos de enfermedad pulmonar intersticial. En el segmento posterior del lóbulo inferior derecho se observa un nódulo de 3 mm. En el lóbulo inferior izquierdo se observa un nódulo de 4 mm en el segmento lateral y una opacidad nodular de 3 mm en el segmento posterior, este último impresiona corresponder a impactación mucosa de la vía aérea. Superficies pleurales normales. Grandes vasos de configuración y calibre normal. Ateromatosis aórtica y de arterias coronarias. Corazón de tamaño normal. No se observa linfonodos mediastínicos mayores de 10 mm. Formación nodular hipodensa en el parénquima hepático compatible con un quiste.

Impresión:
Pequeños nódulos pulmonares de aspecto tomográfico indeterminado. Ateromatosis aortica y de arterias coronarias. No se observaron signos sugerentes de una enfermedad pulmonar intersticial.